Informe de TC de tórax

Hallazgos:
Tráquea y bronquios principales permeables. La evaluación del parénquima pulmonar esta limitada por adquisición en espiración, en estas condiciones no se identifica focos de condensación, atelectasia pasiva y leve aumento de la densidad del parénquima en vidrio esmerilado atribuibles a la adquisición escasamente insuflada. Escasas opacidades intersticiales reticulares y nodulares en la periferia de los lóbulos superiores, sin bronquiectasias por tracción ni panalización. Mediastino libre sin adenopatías. Vía venosa central subclavia derecha con extremo distal en vena cava inferior. Calcificaciones de arterias coronarias. Corazón de tamaño normal. Sonda enteral por esófago torácico con extremo distal dirigido al abdomen. Gruesas várices esofágicas. No observo lesiones óseas destructivas. En la tiroides se observa un nódulo de aproximadamente 10 mm en lóbulo derecho.

Impresión diagnóstica:
Leve alteración pulmonar intersticial sin caracteres de especificidad. Várices esofágicas. Ateromatosis coronaria. Nódulo tiroideo derecho.